Tomografía computada de tórax
Hallazgos: Se observa derrame pleural bilateral de cuantía importante, mayor a derecha. Opacidades en vidrio esmerilado difusas bilaterales, con respeto parcial del lóbulo inferior derecho. En el pulmón derecho se observa respeto periférico. No se observa aumento de grosor del intersticio axial. No se observa engrosamiento septal como hallazgo predominante. En el pulmón izquierdo se observa también un patrón de tipo reticular y algunas discretas dilataciones de estructuras bronquiales, lo que puede deberse a algún grado de organización. El árbol traqueobronquial se observa permeable. Las estructuras vasculares mediastínicas no presentan alteraciones. Línea venosa en vena cava superior. No se observa derrame pericárdico.
Impresión: Enfermedad pulmonar difusa. En el contexto de paciente inmunosuprimido, considerar la posibilidad de neumonia por germen oportunista. La ausencia de septos engrosados y de aumento de grosor del intersticio axial hace poco probable la posibilidad de un edema cardiogénico. La ausencia de compromiso del lóbulo inferior derecho también es elemento en contra de esta posibilidad.